Descripción de hallazgos: Aorta torácica de trayecto y calibre conservado. En la aorta descendente distal se observa un engrosamiento parietal concéntrico, con captación de contraste endovenoso compatible con compromiso inflamatorio. Engrosamiento concéntrico de la arteria subclavia izquierda distal a la emergencia de la arteria vertebral, en un corto trayecto, con leve disminución de calibre a este nivel. También se observa engrosamiento concéntrico de la arteria axilar izquierda, con estenosis estimada en 50%. El resto de los vasos supraaórticos se observan de calibre conservado, sin cambios inflamatorios. Corazón de tamaño normal. Circulación pulmonar conservada. No se observan dilataciones o engrosamientos parietales. Linfonodos hiliares y mediastínicos de tamaño normal. Tráquea y bronquios permeables, de calibre conservado. Parénquima pulmonar sin focos de condensación ni nódulos sospechosos. No se observa derrame pleural.
Impresión diagnóstica: Signos de aortitis en la aorta descendente distal. Cambios inflamatorios parietales en la arteria subclavia y axilar izquierda, esta última con estenosis moderada.